Informe de TC de tórax

Hallazgos:
Vía aérea principal permeable. No se observa focos de condensación ni nódulos de carácter sospechoso. Tampoco derrame pleural. Grandes vasos mediastínicos permeables y de calibre conservado. Placas de ateroma no calcificadas en el arco aórtico y primera porción de los troncos supraaórticos. Dudoso engrosamiento parietal del origen de los troncos supraaórticos, sin alteraciones del tejido adiposo circundante. Corazón de tamaño normal con aumento de grosor de la pared del VI. No se observa derrame pericárdico. No se identifican adenopatías. Cambios postquirúrgicos de la unión gastroesofágica, con hernia hiatal por deslizamiento. Imágenes hiperdensas en cuerpo vertebral cervical inferior. Sin lesiones óseas de carácter agresivo.

Impresión diagnóstica:
Ateromatosis aórtica y de troncos supraaórticos. Dudoso engrosamiento parietal proximal de los troncos supraaórticos, que puede ser mejor caracterizado con RM.